TC DE TÓRAX
DESCRIPCIÓN DE HALLAZGOS: Árbol traqueo-bronquial principal permeable. Pulmones sin imágenes de condensación. Nódulo pulmonar calcificado de 6 mm en el segmento inferior de la língula (imagen 254), sin cambios. Nódulo pulmonar calcificado de 2 mm en el segmento lateral del lóbulo medio (imagen 142), benigno. Superficies pleurales y pericardio sin alteraciones. Corazón de tamaño normal. Grandes vasos mediastínicos de trayecto y calibre normales. No se observa linfonodos mediastínicos aumentados de tamaño. Esqueleto torácico sin lesiones traumáticas ni infiltrativas evidentes.
IMPRESIÓN: Examen sin hallazgos sugerentes de diseminación secundaria en el tórax.